Informe de TC de tórax

Hallazgos:
Árbol tráqueo-bronquial principal permeable. No se observan imágenes de condensación ni nódulos. Atelectasias subsegmentarias en segmentos basales de los lóbulos inferiores. Superficies pleurales y pericardio sin alteraciones. No se observa derrame pleural. Grandes vasos mediastínicos de trayecto y calibre normal. El tronco de la arteria pulmonar se encuentra levemente aumentado de calibre, mide 32 mm. Algunas placas ateromatosas calcificadas en el arco aórtico. Corazón de tamaño normal. No se observa linfonodos mediastínicos ni hiliares aumentados de tamaño. Fractura antigua consolidada del arco posterior de la novena costilla derecha.

Impresión:
Dilatación del tronco de la arteria pulmonar. Ateromatosis cálcica aórtica.